DESCRIPCIÓN DE HALLAZGOS:
Obliteración del bronquio intermedio y del bronquio para el lóbulo inferior derecho, por secreciones. Condensación y atelectasia del lóbulo inferior derecho y lóbulo medio. Atelectasias subsegmentarias en lóbulo inferior izquierdo, lóbulo superior derecho y língula. No se aprecia nódulos sospechosos. Enfisema centrolobulillar aislado. Engrosamiento septal liso leve bilateral. Moderado derrame pleural derecho y mínimo derrame pleural izquierdo, ambos sin signos de loculación. No se observa neumotórax. Aumento de tamaño de la aurícula izquierda. Leve derrame pericárdico. Calcificación valvular aórtica y de arterias coronarias. Grandes vasos mediastínicos de trayecto normal. El tronco de la arteria pulmonar mide 36 mm de diámetro. Ateromatosis calcificada aórtica y de vasos supraaórticos. No se identifica linfonodos mediastínicos aumentado de tamaño. Segmentos visibles del esqueleto torácico sin lesiones óseas destructivas. Secuelas de fracturas costales bilaterales. Ascenso diafragmático derecho. Aumento de atenuación del tejido celular subcutáneo, posiblemente por edema. Mínima ascitis.

IMPRESIÓN:
Condensación y atelectasia de lóbulo inferior derecho lóbulo medio, con signos de obstrucción bronquial por secreciones. Moderado derrame pleural derecho y laminar izquierdo. Signos de congestión pulmonar. Aumento de tamaño de la aurícula izquierda. Dilatación del tronco de la arteria pulmonar. Leve derrame pericárdico. Ateromatosis calcificada coronaria y aórtica. Mínimo enfisema pulmonar.